Informe de TC de tórax

Hallazgos:
Tráquea y bronquios principales permeables. Pulmonares moderadamente expandidos, sin masas, ni áreas de consolidación, tampoco observo nódulos sospechosos. Finas bandas atelectásicas en lóbulo medio, língula y ambos lóbulos inferiores. Leve engrosamiento de los septos inter-lobulillares hacia las bases pulmonares. Aorta de calibre normal con ateroma mixto parietal. Arteria pulmonar de calibre conservado. No hay adenopatías mediastínicas hiliares ni supraclaviculares. Extensas calcificaciones coronarias. Las imágenes del abdomen superior muestran imágenes calcificadas en la vesícula que podrían corresponder a cálculos o vesícula en porcelana. Incidentalmente se ve un nódulo del lóbulo tiroídeo izquierdo, parcialmente intratorácico, de 4 cm.

Impresión:
Gran nódulo tiroídeo izquierdo. No observo masas pulmonares. Ateromatosis significativa de la aorta torácica. Posible colelitiasis.